DESCRIPCIÓN DE HALLAZGOS: Árbol traqueo-bronquial principal permeable. Leve engrosamiento bronquial difuso. Pulmones con opacidades en vidrio esmerilado y condensaciones, difusas y bilaterales, de ubicación periférica y peribroncovascular. Con predominio de las condensaciones en los lóbulos inferiores. Asociada a leve engrosamiento reticular. Algunas de las opacidades en vidrio esmerilado son redondeadas. No se identifican nódulos pulmonares mayores de 5 mm de diámetro. No se identifica derrame pleural. Pericardio sin alteraciones. Corazón de tamaño normal. Grandes vasos mediastínicos de trayecto y calibre normales. Tronco arteria pulmonar de 25 mm de diámetro. Linfonodos mediastínicos de tamaño normal. Esqueleto torácico sin lesiones traumáticas o destructivas evidentes.
IMPRESIÓN DIAGNÓSTICA: Compromiso parenquimatoso pulmonar bilateral multifocal altamente sugerente de corresponder a neumopatía CoVID 19.